Tomografía computada de tórax

Antecedentes clínicos:
Síndrome febril. Síncope.

Hallazgos:
Vía aérea permeable. No se observan focos de condensación o nódulos mayores de 5 mm. Bandas atelectásicas subsegmentarias basales. No se observa derrame pleural. Aorta de trayecto y calibre conservado con algunas placas de ateroma parietales. Arteria pulmonar de calibre normal. Corazón de tamaño normal. Linfonodos mediastínicos e hiliares sin alteraciones. Esófago de grosor conservado. Pequeña hernia hiatal. Estructura ósea sin lesiones destructivas o infiltrativas.

Impresión:
Examen sin hallazgos sugerentes de un compromiso infeccioso en el tórax.